Informe de TC de tórax
Hallazgos: Árbol traqueo-bronquial principal permeable. Pulmones adecuadamente insuflados, sin imágenes de condensación ni nódulos. Proyectil metálico de 12 x 18 mm, alojado en el receso costofrénico posterior izquierdo. No se observa derrame pleural, neumotórax ni colecciones asociados. El bazo, adyacente al proyectil, no presenta lesiones evidentes. Corazón de tamaño normal. Pericardio sin alteraciones. Grandes vasos mediastínicos de trayecto y calibre normales. No se observa linfonodos mediastínicos aumentados de tamaño. Esqueleto torácico sin lesiones traumáticas. Imagen hepática hipodensa, de bordes redondeados, ubicada en el segmento III, de 41 mm de diámetro en su eje mayor, de naturaleza indeterminada.
Impresión diagnóstica: Proyectil metálico en receso costofrénico posterior izquierdo, sin complicaciones actuales. Lesión focal hepática, de naturaleza indeterminada. Se sugiere estudiar de forma dirigida.